TC DE TÓRAX

ANTECEDENTES:
Bacteremia por Streptococo , de foco desconocido (Obs endocarditis).

HALLAZGOS:
Derrame pleural bilateral de leve a moderada cuantía, con fenómenos de atelectasia pasiva en los lóbulos inferiores, sin evidencias de loculación y sin realce de las hojas pleurales. Nódulo sólido paracisural de 5 mm de diámetro en el lóbulo medio, posiblemente linfonodo intrapulmonar (imagen 163). Aorta y arteria pulmonar de calibre normal. Ateromatosis aórtica y de vasos supraaórticos. Cámaras cardíacas de tamaño normal. Pericardio fino. No se observa linfonodos mediastínicos aumentados de tamaño. Adenopatía hiliar derecha medial al bronquio intermedio, de 11 mm de diámetro.

IMPRESIÓN DIAGNÓSTICA:
Derrame pleural bilateral de leve a moderada cuantía sin signos sugerentes de empiema. Fenómenos de atelectasia pasiva en ambos lobulos inferiores. Adenopatía hiliar derecha.